Informe de TC de tórax

Hallazgos:
Tráquea y bronquios principales permeables. Foco de condensación nodular peribroncovascular del segmento basal lateral del lóbulo inferior izquierdo, con dilatación bronquial en su interior, sin cambios. Múltiples nódulos sólidos en todos los lóbulos pulmonares, de distribución aleatoria, algunos de ellos cavitados, con estabilidad de tamaño y número. Superficies pleurales sin alteraciones. Corazón de tamaño normal. Pericardio fino. Grandes vasos mediastínicos de calibre de calibre normal. Calcificaciones en el tronco arterial braquiocefálico derecho. Catéter reservorio de quimioterapia con extremo en vena cava superior. Pequeña hernia hiatal por deslizamiento. No se observan linfonodos aumentado de tamaño. Esqueleto torácico sin lesiones destructivas.

Impresión:
Estabilidad de los nódulos pulmonares en seguimiento. Resto del estudio sin cambios significativos.